HALLAZGOS:
Árbol tráqueo-bronquial principal permeable. Las imágenes nodulares en las regiones apicales de ambos pulmones y del segmento superior del lóbulo inferior derecho compatibles con broncoceles permanecen sin cambios respecto a examen anterior. No se observa cavitaciones ni imágenes en árbol en brote. El mayor de los nódulos mide 24 mm similar al estudio previo, algunos de ellos parcialmente calcificados. Atelectasia del segmento posterior del lóbulo superior derecho y bronquiectasias por tracción en el segmento posterior, sin cambios. No se observan condensaciones. Patrón de atenuación en mosaico en lóbulos superiores y segmento superior del lóbulo inferior derecho, con menor número de vasos en las áreas de menor densidad. Mínimo enfisema pareaseptal y centrolobulillar pulmonar derecho. No se observa derrame pleural. Grandes vasos mediastínicos de trayecto y calibre conservado. Cámaras cardíacas de tamaño normal. Linfonodos mediastínicos de tamaño normal. Prótesis mamarias, con leve cantidad de líquido periprotésico a derecha y realce de la cápsula. Quistes renales izquierdos y hepáticos sin cambios.

IMPRESIÓN:
Secuelas de TBC bilaterales, sin evidencias de enfermedad activa actual. Signos de bronquiolitis constrictiva en lóbulos superiores y lóbulo inferior derecho. Leve enfisema pulmonar. Signos de capsulitis protésica mamaria derecha. Correlacionar con antecedentes clínicos. Resto del estudio sin variaciones.